Descripción de hallazgos:
Tráquea y bronquios principales permeables. Bronquio traqueal para el lóbulo superior derecho. No se observa focos de condensación. Nódulos pulmonares calcificados bilaterales, benignos. Persisten las bandas parenquimatosas calcificadas que retraen la pleura adyacente en el lóbulo superior derecho con extensión al segmento superior del lóbulo inferior ipsilateral. Persiste compromiso difuso de patrón reticular fino y vidrio esmerilado periférico y basal, asociado bronquiolectasias por tracción, sin panalización y sin progresión significativa con respecto a examen previo. No se observa derrame pleural. Corazón de tamaño normal, con ateromatosis cálcica de arterias coronarias. Sin derrame pericárdico. Grandes vasos mediastínicos de trayecto y calibre conservado. Tronco de la arteria pulmonar mide 27 mm. Ateromatosis aórtica y vasos supraaórticos. No se observa linfonodos mediastínicos aumentados de tamaño. No se identifica lesiones traumáticas ni destructivas evidentes.

Impresión:
Hallazgos compatibles con enfermedad pulmonar difusa, con algunos elementos de fibrosis, de patrón inconsistente con UIP, estable. Resto sin variaciones significativas.